TC de tórax

Descripción de hallazgos:
Arbol traqueo bronquial principal permeable Nódulo de 3 mm. en el lóbulo superior derecho. Tres nódulos en el lóbulo medio menores de 4 mm. Nódulo de 3 mm. en el lóbulo inferior izquierdo. Banda atelectásica en el segmento basal anterior del lóbulo inferior derecho. El árbol tráqueo bronquial se observa permeable. No se observan linfonodos mediastínicos aumentados de tamaño. Disminución difusa de los coeficientes de atenuación de hígado compatible con infiltración grasa. Adenopatias paracardias derechas, de 12 y 7 mm de diámetro.

Impresión diagnóstica:
Pequeños nódulos pulmonares de naturaleza indeterminada. Adenopatías paracardíacas derechas. Esteatosis hepática.